Hallazgos:
Discreta traqueomegalia de hasta 27 mm. Tráquea y bronquios principales permeables. Persisten los focos de ocupación del espacio aéreo de predominio periférico en la regiones medias y superiores de ambos campos pulmonares, interfases irregulares, bronquiectasias por tracción y escasas imágenes de panalización en la regiones medias y posteriores. No se han agregado otros focos de condensación, nódulos ni focos de aspecto inflamatorio. Algunas imágenes de vidrio esmerilado y pequeños nódulos pulmonares bilaterales no sospechosos. Bandas atelectásicas en língula y lóbulo medio. No se observan imágenes de derrame pleural ni neumotórax. Vasos del mediastino de calibre y trayecto conservado. Placas ateromatosas calcificadas en aorta. No se observa linfonodos mediastínicos aumentados de tamaño, descritos previamente. Corazón de tamaño normal. Esqueleto torácico sin lesiones traumáticas ni destructivas. Cambios degenerativos de columna dorsal. Tiroides de morfología conservada.

Impresión:
Enfermedad pulmonar intersticial con elementos de fibrosis de predominio superior, compatible con la sospecha de una fibroelastosis. Leve ateromatosis aortica.